Tomografía computada de tórax
Hallazgos: Árbol traqueo bronquial principal permeable. Pulmones sin imágenes de condensación ni nódulos sospechosos. Mínimo enfisema paraseptal en lóbulos superiores, sin cambios. Superficies pleurales y pericardio sin alteraciones. Corazón de tamaño normal. Ateromatosis cálcica de arterias coronarias. Grandes vasos mediastínicos de trayecto y calibre normales. Ateromatosis cálcica de la aorta y troncos supraaórticos. Adenopatías retrocrurales de hasta 16 mm sin cambios significativos. Esqueleto torácico sin lesiones traumáticas ni destructivas. Cambios degenerativos de segmentos dorsales medios.
Impresión diagnóstica: Adenopatías retrocruales. Mínimo enfisema pulmonar. Ateromatosis aórtica y coronaria .